TC de tórax
Descripción de hallazgos: Árbol tráqueo-bronquial principal permeable. Pulmones bien insuflados, sin imágenes de condensación. Nódulo de 3 mm en segmento basal posterior del LID, no evidente en estudio previo (serie 3 img 93). Opacidad nodular subpleural del lóbulo medio de aspecto benigno, sin cambios. No se observa derrame pleural. No se observa linfonodos mediastínicos aumentados de tamaño. Linfonodo paratraqueal inferior izquierdo prominente, mide 8 mm. Corazón de tamaño normal. No se observa derrame pericárdico. Grandes vasos mediastínicos de trayecto y calibre normal. Esqueleto sin lesiones focales Reservorio de quimioterapia, con catéter venoso cuyo extremo se insinúa en vena cava superior.
Impresión: Nódulo pulmonar indeterminado del LID, no evidente en estudio previo.